TC de tórax
Hallazgos: Se logra adecuado contraste a nivel de arteria pulmonar y ramas segmentarias. No se observan defectos de llene sugerentes de trombos. Arteria pulmonar a nivel de la bifurcación de calibre levemente aumentada hasta 32 mm. Cámaras cardiacas de tamaño normal, sin desviación de septo y con relación VD/VI menor a 1. Árbol tráqueo-bronquial principal permeable. Grandes vasos mediastínicos de trayecto y calibre normal. Opacidades lineales del lóbulo superior derecho que impresionan cicatriciales. Fenómenos hipoventilatorios basales izquierdos. No se observa derrame pleural. No se observa linfonodos mediastínicos aumentados de tamaño. Lesiones líticas en clavícula derecha, en esternón y en cuerpo vertebral de T6, T8, T12 y en elementos posteriores de T3. La vertebra T8 además presenta un rasgo de fractura en su plataforma superior y un depósito de material denso compatible con cambios postquirúrgicos.
Impresión diagnóstica: Examen negativo para tromboembolismo pulmonar. Dilatación del tronco de la arteria pulmonar. Lesiones líticas en esqueleto axial descritas.